INFORME DE TC DE TÓRAX

HALLAZGOS:
Aorta y arteria pulmonar de calibre normal, tronco supraaórticos permeables. Arteria subclavia izquierda filiforme, llene por abundantes colaterales de la pared torácica y perivertebrales hacia la vena cava superior. No observo derrame pleural ni pericárdico. Elevación del hemidiafragma izquierdo con fenómeno atelectásicos de la base izquierda asociadas. Traquea y vía aérea central permeable. Bronco estenosis relativa del origen del bronquio lobar inferior izquierdo. No observo nódulos pulmonares sospechosos. No observo evidencia de compromiso intersticial.

IMPRESIÓN:
Estenosis filiforme de la subclavia izquierda, presencia de colaterales venosas. Elevación del hemidiafragma izquierdo. Atelectasia basal izquierda.